Hallazgos: Corazón y vasos del mediastino de calibre y trayecto normal, no hay adenopatías mediastínicas. Reservorio de quimioterapia en pared torácica superior izquierda, con extremo distal de catéter posicionado en vena cava superior. Traquea y bronquios principales permeables. Mínimo enfisema pulmonar. Ya no se observa adenopatía hiliar previamente descrita. No se demostró nódulos pulmonares sospechosos.
Impresión: Sin evidencia de diseminación torácica.